Hallazgos:
Se compara con examen de febrero de 2017. Hallazgos. Vía aérea principal permeable. No se observa focos de condensación. Nódulo sólido de 5 mm en el segmento basal anterior del lóbulo inferior derecho, sin cambios, adyacente a la cisura menor (imagen 227), pudiera corresponder a linfonodo intrapulmonar. No se observa nódulos de carácter sospechoso. No se observa derrame pleural. Grandes vasos mediastínicos permeables y de calibre normal. Corazón de tamaño normal, no se observa derrame pericárdico. Linfonodos actínicos normales. Sin lesiones óseas de carácter destructivo. Discreta incurvación escoliótica de columna dorsal de convexidad derecha.

Impresión diagnóstica:
Sin hallazgos de significado patológico específico.